TC de tórax
Hallazgos: Árbol tráqueo-bronquial principal permeable. Pulmones bien insuflados, sin imágenes de condensación. Nódulo de 5 mm en segmento medial del lóbulo medio. Nódulo de 4 mm en el segmento anterior del LSI. Bandas atelectásicas basales derechas. No se observa derrame pleural. Grandes vasos mediastínicos de trayecto y calibre normal. Ateromatosis aórtica. No se observa linfonodos mediastínicos aumentados de tamaño. Corazón de tamaño normal. Estereotomía con suturas metálicas continuas. Placa y tornillos de osteosíntesis en clavícula izquierda
Impresión diagnóstica: Pequeños nódulos pulmonares de naturaleza indeterminada